Tomografía computada de tórax
Hallazgos: Vía aérea central permeable. Bronquiectasia cilíndricas en el bronquio para el segmento anterior del LSD y para ambos segmentos del LM, asociadas a atelectasia parcial de este ultimo lóbulo. . Bandas atelectasicas bibasales. No observo imagenes de condensacion ni nodulos pulmonares mayores de 3mm. Superficies pleurales lisas, sin derrame. Grandes vasos mediastinicos de trayecto y calibre conservado. Placas de ateroma calcificadas en arco aortico y arteria coronaria principal izquierda. Algunos linfonodos paratraqueales inferiores derechos calcificados. Corazon de tamaño normal. Pericardio sin alteraciones. Nodulo suprarrenal izquierdo, que mide 23mm y tiene 5 UH.
Impresión: Bronquiectasias cilindricas en el Lobulo superior derecho y medio. Atelectasia parcial del lobulo medio, de aspecto retractil. Ateroesclerosis de arco aortico y arteria coronaria izqueirda. Adenoma suprarrenal izqueirdo.